Informe de TC de tórax

Hallazgos:
Tráquea y bronquios principales permeables. Pequeño traqueocele posterolateral derecho. Nódulo sólido de 2 mm en la periferia del LSD (imagen 84). N{odulo sólido de 3 mm en el segmento superior del LID (imagen 134), calcificado. Superficies pleurales sin alteraciones. Corazón de tamaño normal. Pericardio fina. Grandes vasos mediastínicos de trayecto y calibre normal. No se observan linfonodos mayores de 10 mm. Esqueleto tóracico sin lesiones traumáticas ni destructivas.

Impresión diagnóstica:
Pequeño nodulo solido inespecifico en el LSD. Nodulo calcificado de aspecto benigno en el LID.